Hallazgos: Árbol tráqueo-bronquial principal permeable. Grandes vasos mediastínicos de trayecto y calibre normal. Pulmones bien insuflados, condensación del LID. No se observa derrame pleural. Linfonodo subcarinal e hiliar derecho de 16 y 15 mm respectivamente. Otros pequeños linfonodos paratraqueales izquierdos de hasta 10 mm. Corazón de tamaño normal.
Impresión: Foco de condensación LID, compatible con neumonía. Se sugiere controlar. Adenopatias mediastinicas probablemente reactivas.